Descripción de hallazgos:
Vía aérea principal permeable, con tubo traqueal a 13 mm de la carina. Focos de condensación que comprometen gran parte de los lóbulos inferiores, ambos presentan áreas de contenido líquido y burbujas de gas, con realce de periférico, a derecha la de mayor tamaño de 27 x 17 x 18 mm y a izquierda de 30 x 47 x 45 mm. Algunas densidades nodulares centrolobulillares poco definidas en lóbulos superiores. Nódulo calcificado en LSI, benigno. No se observa neumotórax. Derrame pleural laminar izquierdo. Grandes vasos mediastínicos permeables y de calibre conservado. Corazón de tamaño normal. Linfonodos mediastínicos de hasta 11 mm en la región paratraqueal inferior derecha y subcarinal. Catéter central yugular derecho con extremo distal en aurícula derecha. Sonda enteral avanzada a abdomen. Tiroides heterogénea, con nódulos hipodensos bilaterales. Esqueleto torácico sin lesiones destructivas.

Impresión:
Hallazgos compatibles con neumonía necrotizante de lóbulos inferiores. Adenopatías mediastínicas. Tubo traqueal en posición baja. Nódulos tiroideos.